TC DE TÓRAX
ANTECEDENTES: Cáncer de colon en quimioterapia, se compara con tomografía de marzo de 2018.
HALLAZGOS: Tráquea y bronquios fuentes permeables. Ha aparecido extenso derrame pleural izquierdo, con densidad de agua, sin signos de organización ni nódulos pleurales. Determina atelectasia de gran parte del lóbulo inferior y de la língula. También han aparecido varios nódulos en las cisuras del pulmón derecho, de hasta 6 mm. Estabilidad del nódulo en vidrio esmerilado del segmento apical del lóbulo superior derecho. Derrame pleural laminar derecho. Grandes vasos mediastínicos de calibre conservado. Placas de ateroma parcialmente calcificadas aórticas y en el origen de arteria subclavia izquierda. Corazón de tamaño conservado. No se observa derrame pericárdico. No se observa linfonodos mediastínicos mayores de 10 mm. Reservorio de quimioterapia subcutáneo pectoral derecho, con extremo distal de catéter en aurícula derecha. No se observa lesiones óseas destructivas. Pequeños nódulos tiroideos bilaterales, algunos calcificados, sin cambios.
IMPRESIÓN: Extenso derrame pleural izquierdo y derrame laminar derecho. Aparición de nódulos en la superficie pleural derecha, de naturaleza indeterminada. Pequeño nódulo en vidrio esmerilado apical derecho, sin cambios. Ateromatosis aórtica. Nódulos tiroideos.